Informe de TC de tórax
Descripción de hallazgos: Tráquea y bronquios principales permeables. En el parénquima pulmonar se observan opacidades de relleno alveolar de distribución peribronquial y periféricas, mayor en las regiones inferiores de ambos pulmones, relativamente simétrico. Discreto derrame pleural bilateral. No se observa engrosamiento septal destacado ni engrosamiento peri bronco vascular. Ateromatosis aórtica. Corazón aumentado difusamente de tamaño. Calcificaciones en el anillo valvular mitral. Ateromatosis de arterias coronarias. No se observan linfonodos hiliares o mediastínicos aumentados de tamaño.
Impresión diagnóstica: Las alteraciones del parénquima son compatibles con hemorragia alveolar. Cardiomegalia. Ateromatosis aórtica y de arterias coronarias.